TC de tórax

Hallazgos:
Tráquea y bronquios principales permeables. Bronquiolectasias aisladas en segmentos basales anteriores de lóbulos inferiores y segmento lingular superior. Atelectasias subsegmentarias bibasales. Focos parcheados de vidrio esmerilado de predominio peribroncovascular en lóbulos superiores. No se observa focos de condensación ni derrame pleural. Pericardio sin alteraciones. Grandes vasos mediastínicos de diámetro conservado. Ateromatosis parcialmente calcificada aórtica. Corazón de tamaño normal. No se identifican linfonodos mediastínicos mayores a 10 mm. Cambios postquirúrgicos de manga gástrica, con ascenso al tórax de parte del fondo gástrico. En el cuerpo vertebral de D 12, se observa una lesión hipodensa, bien delimitada, de 13 x 8 mm, de aspecto no agresivo, posiblemente hemangioma.

Impresión:
Focos de vidrio esmerilado en lóbulos superiores, que pueden estar en contexto inflamatorio. Ateromatosis aórtica. Hernia hiatal.